Informe de TC de tórax

Hallazgos:
Arbol traqueo bronquial principal permeable, con algunas mucosidades a nivel del bronquio inferior derecho. Traqueocele en el borde postero lateral derecho de la tráquea en su tercio superior de 13 mm. Múltiples bronquiectasias varicosas y saculares de predominio en el pulmón derecho, principalmente hacia el segmento superior del lóbulo inferior a este nivel, asociado a disminución del volumen del parénquima pulmonar ipsi lateral, con relativa expansión del pulmón izquierdo. Persisten áreas de mosaico parcheadas, con menor repsentación de las estructuras vasculares en los segmentos hipodensos, de predominio en lobulos inferiores. Signos de impactación mucosa a nivel de bronquios subsegmentarios basales izquierdos. Grandes vasos mediastínicos de calibre y trayecto normal. La aorta ascendente mide 29 mm y el tronco de la arteria pulmonar mide 22 mm. No se observa linfonodos mediastínicos aumentados de tamaño. Esqueleto óseo torácico sin lesiones. Pequeña hernia de Bochdalek izquierda. Hernia hiatal.

Impresión diagnóstica:
Bronquiectasias saculares y varicosas bilaterales, sin cambios significativos con respecto a examen previo. Signos de bronquiolitis constrictiva